TC de tórax
Hallazgos: Tráquea y grandes bronquios permeables, de calibre normal. Parénquima pulmonar de volumen y arquitectura conservados, sin masas o nódulos sospechosos. Superficies de la pleura y pericardio sin alteraciones. Mediastino libre, sin adenopatías. Corazón y grandes vasos de calibre y trayecto normales. En la estructura ósea torácica no se observa lesiones destructivas.
Impresión: Sin evidencia de diseminación torácica.